TOMOGRAFÍA COMPUTADA DE TÓRAX
DESCRIPCIÓN DE HALLAZGOS: Árbol traqueo bronquial principal permeable. No hay focos de condensación ni derrame pleural. No hay nódulos pulmonares sólidos mayor a 3 mm. Superficies pleurales y pericárdicas sin alteraciones. Grandes vasos mediastínicos son de trayecto y calibre conservado. La arteria aorta ascendente mide 37 mm, la arteria aorta descendente 24 mm y el tronco de la arteria pulmonar 24 mm. Algunas pequeñas placas de ateromatosis calcificada aórtica y en troncos supraaórticos. Silueta cardiaca de tamaño normal. Linfonodos mediastínicos de tamaño normal. Parénquima tiroideo normal. Lesiones degenerativas de cuerpos vertebrales. Fracturas costales anteriores bilaterales
IMPRESIÓN: Examen sin hallazgos sugerentes de enfermedad neoplásica en el tórax. Ateromatosis aórtica y coronaria.